HALLAZGOS:
Tráquea y bronquios de calibre normal, permeables. Significativo aumento de tamaño de la masa pulmonar del lóbulo inferior derecho, actualmente de morfología lobulada, con dos lóbulos de mayor tamaño que miden 50 x 34 y 40 x 25 mm en sus diámetros axiales principales (examen previo 20 x 17 mm). Esta lesión descrita amputa el bronquio para el segmento basal lateral del lóbulo inferior derecho e impronta ramas de la vena pulmonar inferior. Se han agregado algunos nódulos pulmonares bilaterales de hasta 5 mm (ejemplos: imagen 59 en el segmento apical del LSI, imágenes 169 y 233 en segmentos superior y basal lateral del LID respectivamente). No se observa derrame pleural. Pericardio fino. Corazón de tamaño normal. Grandes vasos mediastínicos de calibre conservado. Aorta calibre y trayecto normal, con algunas placas parietales ateromatosas calcificadas. Incremento de tamaño de los conglomerados de adenopatías mediastínicas paratraqueal izquierdo - subaórtico e hiliares bilaterales, con un conglomerado hiliar izquierdo de mayor tamaño, que actualmente mide 35 mm (previo 28 mm). Incremento de tamaño de las adenopatías supraclavicular izquierda que mide 17 mm (antes 12 mm), así como de la retropectoral izquierda de 10 mm. Se ha retirado catéter de quimioterapia. Significativo incremento de tamaño de la metástasis ósea asociada a masa de partes blandas del arco anterior de la tercera costilla derecha, que mide actualmente 84 x 50 mm. No nuevas lesiones óseas infiltrativas evidentes en esqueleto torácico.

IMPRESIÓN:
Significativo aumento tamaño de la lesiones metastásicas pulmonar y costal derecha. También se han agregado pequeños nódulos pulmonares bilaterales de aspecto secundario. Aumento de tamaño de las adenopatías y conglomerados adenopáticos en mediastino, hiliares bilaterales, supraclavicular y pectoral izquierdas.